Tomografía computada de tórax
Hallazgos: Examen técnicamente adecuado, con buena opacificación de la arteria pulmonar y sus ramas. No se observan defectos de llene categóricos en el árbol arterial pulmonar compatibles con trombos. Tronco de la arteria pulmonar de 20 mm de diámetro. Corazón de tamaño normal. Conglomerado de adenopatías mediastínicas e hiliares bilaterales, confluyentes, mal definidas, que conforman masas y en el hilio derecho determinan una importante disminución de calibre de la rama derecha distal de la arteria pulmonar e interlobar ipsilateral así como sus ramas segmentarias y subsegmentarias proximales, con flujo preservado hacia distal. En particular, la masa hiliar derecha además determina disminución del calibre de los bronquios principales a izquierda, descrito en examen previo. Estas lesiones también contactan los vasos en el mediastino anterior, el arco aórtico, la vena cava superior y la rama principal izquierda de la arteria pulmonar, que impresionan de diámetro conservado. Se identifican en este estudio contrastado adenopatías subcarinales de hasta 20 mm con realce periférico y centro de aspecto necrótico. Atelectasia parcial de los lóbulos pulmonares a derecha, de predominio en el LM y LID, que ha aumentado en relación a examen previo. Incontables nódulos pulmonares bilaterales sólidos con distribución aleatoria, de similares características en cuanto a cantidad y tamaño. No se observan focos de condensación. Engrosamiento nodular del intersticio septal y peribroncovascular bilateral, de predominio derecho, sin cambios significativos. Leve a moderado derrame pleural derecho y leve a izquierdo, de mayor cuantía. Se identifican en este estudio numerosos nódulos pleurales bilaterales mayores a derecha, destacando uno de 19 mm a derecha (imagen 176) y otro a izquierda de 15 mm (imagen 250) que impresionan respetar el plano adiposo subyacente. Resto del examen sin cambios.
Impresión: Examen sin evidencias de tromboembolismo pulmonar. Conglomerado de adenopatías mediastínicas e hiliares bilaterales, descritas previamente. Compromiso pulmonar bilateral intersticio - nodular, compatible con linfangitis carcinomatosa de similares características. Derrame pleural bilateral de mayor cuantía, con nódulos pleurales bilateral sugerentes de diseminación secundaria.